Tomografía computada de tórax
Descripción de hallazgos: Árbol tráqueo-bronquial principal permeable. Derrame pleural moderado izquierdo con atelectasia pasiva del segmento basal posterior. Múltiples nódulos pleurales izquierdos, de hasta 22 mm (imagen 143). Nódulo pulmonar de 4 mm en el LID (imagen 230). Focos de vidrio esmerilado en el segmento basal posterior del LID, posiblemente fenómenos hipoventilatorios. Fibrosis focal medial del LID periostofítica. Corazón de tamaño normal. Pericardio sin alteraciones. Grandes vasos mediastínicos de trayecto y calibre normal. Ateromatosis aorto-coronaria. Adenopatías epipericárdicas, prevasculares, subcarinales y en hilio pulmonar izquierdo.
Impresión diagnóstica: Derrame pleural izquierdo de aspecto neoplásico, con nódulos pleurales según lo descrito. Adenopatías en el hilio pulmonar izquierdo y mediastino. Nódulo pulmonar derecho de naturaleza indeterminada. Ateromatosis aortocoronaria.